Tomografía computada de tórax

Descripción de hallazgos:
Aorta torácica de calibre y trayecto conservados en todos sus segmentos. Placas marginales aisladas parietales en arco aórtico. Las arterias bronquiales emergen de la aorta descendente, siendo de calibre menor a 2mm. Tronco de la arteria pulmonar de 26 mm de diámetro. No se observan defectos de llene en arterias segmentarias ni subsegmentarias arteriales que sugieran trombos. Corazón de tamaño normal. Adenopatías paratraqueales superiores derechas de hasta 11mm, paratraqueal inferior derecha de 13mm, hiliares bilaterales de hasta 11mm. Derrame pleural cisural bilateral. Pericardio sin alteraciones. Árbol traqueo-bronquial principal permeable. Pequeño traqueocele hacia el aspecto posterior y lateral de la tráquea sin signos de complicación actual. Pulmones parcialmente insuflados. Extenso compromiso del pulmón derecho, caracterizado por opacidad en vidrio esmerilado y engrosamiento septal, que presenta un gradiente mayor hacia las bases, donde además se observan zonas de condensación, mayor a nivel peribroncovascular. Existen algunos nódulos y áreas mal definidas con atenuación en vidrio esmerilado lingular y basal izquierdo. Fracturas consolidadas en cuarto, quinto y séptimo arco costal izquierdo. En los cortes de abdomen superior se identifica hígado con bordes romos y superficie nodular, aumento del lóbulo caudado, asociado a esplenomegalia.

Impresión:
Extenso compromiso pulmonar derecho y en menor medida basal izquierdo,inespecífico, sugiere corresponder a hemorragia alveolar. Arterias bronquiales de calibre conservado. Examen sin evidencias categóricas de tromboembolismo pulmonar. Adenopatías mediastínicas, inespecíficas. Signos de daño hepático crónico asociado a hipertensión portal, caracterizado por esplenomegalia.